TC de tórax
Hallazgos: Arbol tráqueo bronquial permeable. Se observan múltiples nódulos bilaterales los de mayor tamaño ubicado a derecha: En el segmento apical del lóbulo superior de 4 mm. en el segmento lateral del lóbulo medio de 3 y de 5 mm. y medial del lóbulo medio de 4 mm. y en los segmentos basales lateral y posterior de 5 y 6 mm. respectivamente. A izquierda: en el segmento superior del lóbulo inferior de 3 mm. y en el segmento basal lateral del lóbulo inferior de 2 mm. Corazón de tamaño conservado. Aorta de trayecto y calibre habitual. No se observan linfonodos mediastínicos aumentados de tamaño. Como hallazgo incidental se observa múltiples imágenes quísticas hepáticas, renales y pancreáticas en esta última con calcificaciones periféricas. Atrofia tiroidea.
Impresión: Pequeños nódulos pulmonares bilaterales. Se sugiere control en plazo no mayor de 6 meses. Quistes hepáticos, renales y pancreáticos. Se sugiere correlacionar con antecedentes clínicos.